TC de tórax

Descripción de hallazgos:
Árbol traqueo-bronquial principal permeable. Pulmones sin imágenes de condensación ni nódulos. Superficies pleurales y pericardio sin alteraciones. Corazón de tamaño normal. Dilatación de la aorta ascendente que alcanza 48 x 49 mm. Tambien impresiona dilatada la raíz aórtica, en este estudio no gatillado. Algunas placas ateromatosas calcificadas parietales. La arteria pulmonar tiene un calibre normal, mide 28 mm. No se observa linfonodos mediastínicos aumentados de tamaño. Esqueleto torácico sin evidencia lesiones traumáticas ni destructivas. Algunos cambios degenerativos multisegmentarios de la columna dorsal.

Impresión diagnóstica:
Examen sin evidencia diseminación de primario conocido al tórax. Dilatación de la aorta ascendente. Ateromatosis aórtica.